Hallazgos:
Reservorio de quimioterapia supraclavicular derecho con extremo distal en vena cava superior. Lóbulo tiroideo derecho aumentado de tamaño hacia posterior, con imágenes quísticas en su espesor. Árbol traqueo-bronquial principal permeable. No observo imágenes de condensación. Pequeño nódulo en vidrio esmerilado en el segmento posterior de lóbulo superior derecho de 5 mm (imagen156), sin variación respecto a examen previo. Opacidad alargada paracisural en segmento superior de lóbulo inferior derecho (imagen 190), con aspecto de linfonodo intrapulmonar, sin cambios. No se observa otros nódulos mayores a 4 mm. Superficies pleurales y pericárdicas sin alteraciones. Corazón de tamaño normal. Grandes vasos de calibre y trayecto normales. No se observa linfonodos mediastínicos aumentados de tamaño. No se observa lesiones óseas traumáticas ni infiltrativas.

Impresión:
Examen sin cambios significativos respecto a estudio previo.